Informe de TC de tórax

Hallazgos:
Árbol traqueobronquial permeable. Distorsión de arquitectura pulmonar, caracterizado por bronquiectacias cilíndricas, algunas varicosas, asociadas a bandas parenquimatosas que producen retracción y disminución de volumen pulmonar en lóbulos superiores. Nódulos calcificados en ambos ápices, el mayor de ellos de 14mm (imagen 87). Además nódulo de 6mm, con bordes irregulares, en segmento superior del lóbulo inferior derecho (Imagen 143) y de 5mm calcificado parcialmente, en segmento basal lateral derecho (imagen 203). No se observan focos de condensación ni signos inflamatorios de la vía aérea distal. Superficies pleurales y pericardio sin alteraciones. Sin derrame pleural. Corazón de tamaño normal. Grandes vasos mediastínicos de trayecto y calibre conservado, con placas calcificadas aórticas, coronarias y de vasos supraórticos. Linfonodos mediastínicos de tamaño normal. Dos linfonodos mediastínicos calcificados (grupos 10R y 6). Hernias diafragmáticas posteriores con contenido adiposo. Esqueleto del torácico sin lesiones evidentes de aspecto infiltrativo.

Impresión:
Atelectasia cicatricial, granulomas calcificados y bronquiectasias en ambos lóbulos superiores Nódulo de contorno irregular en lóbulo inferior derecho, que si bien puede corresponder a una lesión cicatricial, se sugiere controlar en 6 meses. Ateromatosis aortocoronaria y supraórtica.